Descripción de hallazgos: Árbol traqueo bronquial principal permeable. No se identifican imágenes de condensación ni nódulos pulmonares sospechosos. No se observa derrame pleural. Pericardio fino. Grandes vasos mediastínicos son de trayecto normal. Tronco de la arteria pulmonar mide 32 mm de diámetro. Corazón aumentado de tamaño a expensas de cavidades izquierdas. Glándula tiroides aumentada de tamaño, en su lóbulo izquierdo se identifica un nódulo de 48 x 39 mm, de contorno bien delimitado, con realce heterogéneo y calcificaciones periféricas, el cual produce desplazamiento de estructuras adyacentes. Linfonodos mediastínicos son de tamaño normal. No se observan lesiones de aspecto traumático ni infiltrativo en esqueleto torácico. Espondilosis dorsal.
Impresión diagnóstica: Nódulo tiroideo izquierdo.